Descripción de hallazgos:
Árbol traqueo-bronquial principal permeable con algunas secreciones. Enfisema pulmonar centrilobulillar con algunas áreas confluentes algo mayor en zonas superiores y paraseptal. Imágenes quísticas y bronquiectasias agrupadas en el segmento superior del lóbulo inferior derecho. Signos de atrapamiento aéreo que se hacen evidentes con la espiración, asociado a engrosamiento de las paredes bronquiales y algunos nódulos centrilobulillares periféricos. En el segmento apicoposterior del lóbulo superior izquierdo se identifica un nódulo sólido de 14 mm de diámetro máximo, con densidad de partes blandas (20 HU), de contornos definidos y marginado por vidrio esmerilado y engrosamiento de los septos adyacentes. Superficies pleurales y pericardio sin alteraciones. Corazón de tamaño normal. Grandes vasos de calibre y trayecto conservados. Placas ateromatosas mixtas aórticas. Adenopatía paratraqueal inferior derecha de 10 mm. Linfonodo hiliar derecho con calcificación central de 9 mm. Esqueleto torácico sin lesiones traumáticas ni infiltrativas evidentes. Nódulos tiroideos hipodensos bilaterales de hasta 8 mm.

Impresión diagnóstica:
Nódulo pulmonar sólido en lóbulo superior izquierdo de aspecto sospechoso. Puede ser mejor caracterizado con PET TC o eventual estudio histológico. Moderado enfisema pulmonar y signos de atrapamiento aéreo sugerentes de enfermedad de la vía aérea pequeña. Bronquiectasias y quistes pulmonares agrupados en lóbulo inferior derecho. Ateromatosis aórtica. Nódulos tiroideos bilaterales.